Informe de TC de tórax

Hallazgos:
Vía aérea principal permeable, con algunos fenómenos de impactación mucosa en la tráquea superior. Opacidades en vidrio esmerilado pulmonares bilaterales, de predominio a derecha especialmente en el lóbulo medio y lóbulo inferior. Algunas opacidades de relleno alveolar en lóbulos superiores y segmento superior del lóbulo inferior izquierdo. Nódulos pulmonares bilaterales menores de 10 mm de distribución al azar, inespecíficos. Imágenes cicatriciales en los vértices pulmonares, mayor a izquierda, con cavidad residual de aproximadamente 28 x 23 mm, asociada a fenómenos de retracción del parénquima adyacente, sin cambios significativos. No se observa derrame pleural. Leve engrosamiento pleural basal izquierdo, probablemente de origen residual. Grandes vasos mediastínicos de trayecto y calibre conservados. Linfonodos mediastínicos menores de 10 mm. Aumento de tamaño del ventrículo izquierdo.

Impresión:
Opacidades en vidrio esmerilado pulmonares bilaterales, que pueden estar en contexto de hemorragia alveolar reciente. Pequeños focos de condensación pulmonares bilaterales. Nódulos pulmonares bilaterales de naturaleza indeterminada. Imágenes cicatriciales apicales, con cavitación a izquierda y leve engrosamiento pleural izquierdo, probablemente en relación a secuelas de TBC. Aumento de tamaño del ventrículo izquierdo.